Informe de TC de tórax

Descripción de hallazgos:
Examen técnicamente adecuado, con buena opacificación de la arteria pulmonar y sus ramas. No se observan defectos de llene en el árbol arterial pulmonar compatibles con trombos. Tronco de la arteria pulmonar de 29 mm de diámetro. Cámaras cardiacas de tamaño conservado, con relación VD/VI < 1. Calcificaciones valvulares mitral y aórtica. Placas de ateroma calcificadas en el arco aórtico, en las arterias coronarias y en el origen de los vasos supraaórticos. Linfonodos mediastínicos aumentados de tamaño, de hasta 12 mm paratraqueales izquierdos. Leve derrame pleural bilateral, mayor a derecha. No se observa derrame pericárdico. Árbol traqueo-bronquial principal permeable. No se observan imágenes de condensación ni nódulos pulmonares de carácter sospechoso. Opacidades en vidrio esmerilado en ambas bases, predominantemente hacia los segmentos basales posteriores de ambos lóbulos inferiores, asociado a engrosamiento septal liso. Atelectasias subsegmentarias bibasales. Esqueleto torácico sin lesiones traumáticas ni infiltrativas evidentes.

Impresión:
Examen sin evidencias de tromboembolismo pulmonar. Signos de edema pulmonar, asociado a leve derrame pleural bilateral. Adenopatías mediastínicas. Ateromatosis aorto-coronaria.